TC DE TÓRAX
HALLAZGOS: Tubo endotraqueal con extremo a 54 mm de la carina. Ocupación completa del lumen del bronquio para el lóbulo inferior izquierdo. Extensas opacidades de relleno alveolar asociadas a vidrio esmerilado de predominio peribroncovascular, difusas, en ambos campos pulmonares,mayores hacia el lóbulo superior derecho. Condensación y atelectasia completa de los lóbulos inferiores. Derrame pleural bilateral, de densidad líquida. No se observa neumotórax. Grandes vasos mediastínicos de calibre y trayecto conservado. Corazón de tamaño normal, no se observa derrame pericárdico. Calcificaciones en arterias coronarias. Catéter yugular derecho con extremo distal en vena cava superior. No se observan linfonodos mediastínicos aumentados de tamaño. Sonda enteral con extremo distal en cámara gástrica. Severa cantidad de líquido libre peritoneal y signos de daño hepático crónico avanzado. Esqueleto torácico sin lesiones destructivas.
IMPRESIÓN: Extenso compromiso alveolar bilateral, que pudiera corresponder a neumonia multifocal o a hemorragia alveolar. Atelectasia y condensación de los lóbulos inferiores, con signos de obstrucción bronquial en el lóbulo inferior izquierdo. Moderado derrame pleural bilateral. Ascitis severa y signos de DHC. Ateromatosis coronaria.